DESCRIPCIÓN DE HALLAZGOS:
Árbol traqueobronquial principal permeable. Tapones mucosos en la vía aérea distal en lóbulos superiores Ascenso del hemidiafragma derecho, asociado a banda atelectásica adyacente y opacidad paracisural en lóbulo medio de aspecto atelectásico, de similares características en comparación con estudio previo. No han aparecido imágenes de condensación ni nódulos mayores de 3 mm. El pequeño nódulo de 2 mm en el segmento posterior del lóbulo superior derecho no presenta variaciones significativas. Superficies pleurales y pericardio sin alteraciones. Grandes vasos mediastínicos de trayecto y calibre normal. Corazón de tamaño normal. No se observa linfonodos mediastínicos ni axilares de tamaño aumentado. Esqueleto torácico sin lesiones traumáticas ni infiltrativas evidentes. Reservorio de quimioterapia en región pectoral derecha, con extremo distal de su catéter insinuado en aurícula derecha, sin cambios. Calcificación en la glándula mamaria izquierda, sin variaciones.

IMPRESIÓN:
Sin evidencia de diseminación secundaria y sin cambios.